Tomografía computada de tórax
Hallazgos: Árbol traqueo-bronquial principal permeable. Pulmones adecuadamente insuflados, no se observan focos de condensación. El nódulo sólido a nivel del lóbulo medio descrito en exámenes previos prácticamente ha desaparecido. No se observan otros nódulos sospechosos. Superficies pleurales y pericardio sin alteraciones. Corazón de tamaño normal. Grandes vasos mediastínicos de trayectos y calibre normales. Reservorio de quimioterapia en tejido subcutáneo subclavio derecho con catéter venoso central subclavio, que presenta extremo distal en tronco braquiocefálico derecho. Tiroides aumentada difusamente de tamaño, sin cambios. Esclerosis del pedículo de T8 sin cambios. No se observan lesiones óseas de carácter agresivo.
Impresión: Nódulo pulmonar derecho en remisión.